TOMOGRAFÍA COMPUTADA DE TÓRAX
HALLAZGOS: Examen técnicamente adecuado, con buena opacificación de la arteria pulmonar y sus ramas. No se observan defectos de llene en el árbol arterial pulmonar compatibles con trombos. Tronco de la arteria pulmonar de 26 mm de diámetro. Cámaras cardiacas de tamaño conservado, con relación VD/VI < 1. Grandes vasos mediastínicos sin alteraciones. No se observan linfonodos mediastínicos aumentados de tamaño. Linfonodos hiliar derecho de hasta 14 mm. Superficies pleurales y pericardio sin alteraciones. Árbol traqueo-bronquial principal permeable. Engrosamiento de las paredes bronquiales. Hiperinsuflación pulmonar. Algunos nódulos centrolobulillares con configuración de árbol en brote en el segmento posterior del lóbulo superior derecho y en el segmento anterior del lóbulo superior izquierdo. Opacidades nodulares de relleno alveolar en el segmento anterior del lóbulo superior derecho, en el segmento superior del lóbulo inferior derecho. Engrosamiento septal liso y retículo intralobulillar de predominio en ápices, en segmento posterior del lóbulo superior derecho, en segmento superior del lóbulo inferior derecho y periférico en ambas bases. Nódulo de 6 mm apical del lóbulo superior derecho. Atelectasia del segmento lateral del lóbulo medio, subsegmentaria de la língula y atelectasia subsegmentaria paralela a la pleura basal derecha. Esqueleto torácico sin lesiones traumáticas ni infiltrativas evidentes.
IMPRESIÓN DIAGNÓSTICA: Examen sin evidencias de tromboembolismo pulmonar actual. Hiperinsuflación pulmonar. Algunos nódulos centrolobulillares con configuración de árbol en brote bilateral. Puede estar en el contexto de bronquiolitis respiratoria. Opacidades nodulares de relleno alveolar en lóbulo superior e inferior derecho. Considerar origen inflamatrio-infeccioso. Engrosamiento septal y retículo intralobulillar bilateral según lo descrito, reflejando compromiso intersticial que puede estar dado por congestión, infiltración o fibrosis. LInfonodo hiliar derecho aumentado de tamaño. Nódulo pulmonar sólido del lóbulo superior derecho de naturaleza indeterminada.